TC de tórax
Descripción de hallazgos: Traquea y bronquios permeables, de calibre normal. No se observan focos de condensación ni nódulos sospechosos. Superficies pleurales normales, sin derrame. Aorta torácica y arteria pulmonar de calibre conservado. Corazón de tamaño normal. Linfonodos hiliares y mediastínicos de tamaño normal. Adenopatías paracardíacas, la mayor de ellas adyacente a la vena cava inferior de 8 mm No se identifican lesiones óseas.
Impresión: Adenopatías paracardíacas.